Tomografía computada de tórax
Descripción de hallazgos: El examen muestra una dilatación sacular aneurismática en el cayado aórtico, la cual presenta un cuello amplio de hasta 36 mm y un diámetro máximo de 26 mm. No se observa hematoma circundante ni cambios inflamatorios adyacentes, sus bordes son bien delimitados. Adyacente a este hallazgo, en el aspecto anterior, se aprecia una placa hipodensa ulcerada y escasas placas calcificadas. No se identifican flaps de disección ni signos de trombosis. La aorta ascendente mide 36 mm. La aorta descendente mide 26 mm. Normal nacimiento de los troncos supra aórticos con algunas placas de ateroma calcificadas en su origen que no determina estenosis significativa. Tronco de la arteria pulmonar de calibre normal. Corazón de tamaño normal. Árbol tráqueo-bronquial principal permeable. Pulmones sin focos de condensación. Nódulo sólido de 6 mm en el segmento apical del LSD. Dos nódulos sólidos de 4 mm en el segmento anterior del LSD. Dos nódulos sólidos de 3 mm en el lóbulo medio. Nódulo sólido de 6 mm en el segmento lateral del LID. Nódulo sólido de 3 mm en el segmento lingular. Enfisema centrolobulillar y paraseptal en ambos lóbulos superiores y en tercio medio de ambos campos pulmonares. No se observa derrame pleural. No se observa linfonodos mediastínicos aumentados de tamaño.
Impresión: Aneurisma sacular en el aspecto inferior del cayado aórtico, parcialmente visible en examen previo, sin signos de complicación actual. Placa de ateroma hipodensa ulcerada en el cayado aórtico. Enfisema centrolobulillar y paraseptal de predominio en ambos lóbulos superiores. Nódulos pulmonares sólidos bilaterales, indeterminados. Se sugiere controlar.